Informe de TC de tórax

Hallazgos:
Árbol traqueobronquial principal permeable. Pulmones insuflados, de volumen y arquitectura en límites normales. No observo nódulos pulmonares sospechosos. Escasas imágenes de impactación mucosa bronquial. Superficies pleurales, pericardio sin alteraciones. Ateromatosis cálcica moderada de la aorta torácica. No observo derrame pleural ni pericárdico. Cambios degenerativos de la columna dorsal.

Impresión:
Sin evidencia de diseminación torácica.